Tomografía computada de tórax
Hallazgos: Árbol traqueobronquial principal permeable. Engrosamiento de septos interlobulillares y opacidades en árbol en brote de predominio en lóbulos inferiores. No observo imagen de consolidación. Derrame pleural izquierdo de leve cuantía, laminar. Corazón de tamaño normal, no observo derrame pericárdico. Los vasos mediastino son de calibre normal. No hay adenopatías hiliares ni mediastínicas. Imágenes de impactación mucosa bronquial de predominio en lóbulos inferiores.
Impresión: Signos de bronquiolitis de predominio en lóbulos inferiores, leve derrame pleural izquierdo. Con respecto a tomografía precedente (28 de octubre) no se observan cambios significativos.